TC de tórax

Hallazgos:
Árbol tráqueo-bronquial principal permeable. Grandes vasos mediastínicos de trayecto y calibre normal. Pulmones bien insuflados, sin imágenes de condensación ni nódulos. No se observa derrame pleural. No se observa linfonodos mediastínicos aumentados de tamaño. Corazón de tamaño normal. El cuerpo del esternon presenta leve inclinación hacia la derecha (6 grados), lo que determina asimetría de los arcos costales (los izquierdos mas anteriores que los derechos).

Impresión:
Asimetria de la pared toracica por inclinacion esternal